Tomografía computada de tórax

Hallazgos:
Árbol traqueo-bronquial principal permeable. No se observan imágenes de condensación ni nódulos sospechosos. Superficies pleurales y pericardio sin alteraciones. Corazón tamaño normal. Grandes vasos mediastínicos de calibre y trayecto conservados. No se identifica linfonodos mediastínicos aumentados de tamaño. No se observa lesiones óseas infiltrativas. Osteocondrosis y acuñamiento leve de cuerpos vertebrales dorsales medios e inferiore, descritos en radiografías previas. Clips quirúrgicos en lecho vesicular. Bazo no visualizado, con algunos clips quirúrgicos en su lecho.

Impresión:
Examen sin hallazgos de significado patológico.